TOMOGRAFÍA COMPUTADA DE TÓRAX
HALLAZGOS: Árbol tráqueo-bronquial principal permeable. Pulmones bien insuflados, sin imágenes de condensación. Nódulos sólidos de 2 y 3 mm en el segmento apical del lóbulo superior derecho (imagen 65 y 59). Nódulo sólido poligonal de 6 mm en el segmento anterior del lóbulo superior derecho (imagen 93), adyacente a la cisura. Nódulo sólido de 3 mm en el segmento lateral del lóbulo medio (imagen 120) Nódulo sólido de 2 mm en el segmento basal anterior del lóbulo inferior derecho (imagen 120). Nódulo subpleural de 2 mm en el segmento basal posterior del lóbulo inferior derecho (imagen 150). Imagen poligonal sólida del segmento basal anteromedial del lóbulo inferior izquierdo (imagen 150). No se observa derrame pleural. Linfonodo paracardiaco derecho de 6 mm. Corazón de tamaño normal. Grandes vasos mediastínicos de trayecto y calibre normal.
IMPRESIÓN: Nódulos sólidos pulmonares bilaterales de naturaleza indeterminada sin cambios en relación a examen previo. Los nodulos poligonales posiblemente corresponden a linfonodos intrapulmonares.